Tomografía computada de tórax

Hallazgos:
Tubo traqueal con su extremo a 31mm de la carina. Atelectasia del lóbulo inferior izquierdo, del lóbulo medio y de algunos segmentos del lóbulo inferior derecho y superior izquierdo, con contenido mucoso intrabronquial. También se observa una imagen redondeada con densidad de partes blandas en el bronquio fuente derecho. Neumotorax severo a derecha, con algunos tabiques, con desplazamiento de estructuras mediastínicas. Derrame pleural bilateral leve, mayor a derecha. Enfisema centrolobulillar leve en lóbulo superior derecho, sin cambios. Pericardio sin alteraciones. Corazón aumentado de tamaño. Aorta ascendente levemente dilatada, mide hasta 44 mm, con algunas placas de ateroma parcialmente calcificadas, sin cambios. Marcapaso unicameral en hemitórax izquierdo, con electrodo con extremo distal en ventrículo derecho. Catéter yugular derecho con su extremo en la vena cava superior. No se observan linfonodos mediastinicos aumentados de tamaño. Fractura por aplastamiento con acuñamiento anterior de T6, sin cambios. Sonda con su extremo en el fondo gástrico.

Impresión:
Neumotorax severo a derecha. Derrame pleural bilateral mayor a derecha. Atelectasia del lóbulo inferior izquierdo, lóbulo medio y de algunos segmentos del lóbulo inferior derecho y superior izquierdo. Aumento de calibre de la aorta ascendente, sin cambios significativos. Leve enfisema centrolobulillar a derecha. Nota: Se avisa hallazgos a médico tratante.